HALLAZGOS: Árbol traqueo-bronquial principales permeables. No se identifican imágenes de condensación. No se observan nódulos pulmonares sospechosos. Escasas imágenes enfisematosas aisladas en lóbulos superiores. Pericardio sin alteraciones. No se identifica derrame pleural. Grandes vasos mediastínicos de calibre y trayecto conservados. Corazón de tamaño normal. No se identifican linfonodos mediastínicos aumentado de tamaño. Esqueleto torácico sin lesiones de aspecto infiltrativo ni destructivo evidente. Nódulo hipodenso tiroideo izquierdo de 6 mm.
IMPRESIÓN DIAGNÓSTICA: Examen sin evidencia de diseminación torácica. Pequeño nódulo tiroideo izquierdo.